TC DE TÓRAX

DESCRIPCIÓN DE HALLAZGOS:
Vía aérea principal permeable. Ha aparecido moderado derrame pleural a derecha y laminar a izquierda, que determina atelectasia parcial de los lóbulos inferiores y de la língula. Pequeños nódulos en el tejido adiposo extrapleural del lóbulo superior izquierdo de hasta 6 mm, no presentes en examen previo, con aspecto de adenopatías. No se observa nódulos mayores de 5 mm en las porciones valorables del parénquima pulmonar. Defectos de lleno hipodensos y dilatación de ramas de la arteria pulmonar para los segmentos anterior del lóbulo superior derecho, anterior del lóbulo superior izquierdo y basal anteromedial del lóbulo inferior izquierdo compatibles con trombos, en este estudio no angiográfico. Corazón de tamaño normal. Leve derrame pericárdico. Linfonodos cervicales inferiores aumentados de tamaño, el mayor izquierdo de 21 mm, con áreas centrales hipodensas, que en examen previo medía 12 mm. Algunos linfonodos subaórticos, paracardíacos bilaterales y en las cadenas mamarias internas aumentados de tamaño hasta 8 mm, mayores de que en examen previo (6 mm). Signos de edema del tejido adiposo subcutáneo en pared torácica inferior. Catéter reservorio en región pectoral derecha con extremo distal en aurícula derecha. Esqueleto torácico sin lesiones infiltrativas.

IMPRESIÓN:
Moderado derrame pleural derecho y leve a izquierda. Adenopatías cervicales inferiores, pleurales izquierdas y mediastínicas bilaterales, de mayor tamaño que en examen previo. Tromboembolismo pulmonar segmentario bilateral, sin signos de sobrecarga ventricular derecha. Leve derrame pericárdico.